TC de tórax
Descripción de hallazgos: Examen técnicamente adecuado, con buena opacificación de la arteria pulmonar y sus ramas. No se observan defectos de llene en el árbol arterial pulmonar compatibles con trombos. Tronco de la arteria pulmonar de 29 mm de diámetro. Cámaras cardiacas de tamaño conservado, con relación VD/VI < 1. Stent esófago gástrico que atraviesa una zona de engrosamiento parietal de aspecto neoplásico conocida. El extremo distal se encuentra en el fondo gástrico y el extremo proximal en el tercio distal del esófago. A la altura del extremo proximal del stent se observa un engrosamiento parietal del esófago con gas extraluminal sugerente de perforación, sin colecciones evidentes. Grandes vasos mediastínicos de trayecto normal. Dilatación de la aorta ascendente, mide 43 mm de diámetro. Arteriosclerosis aórtica, de troncos supraaórticos y arterias coronarias. Superficies pleurales y pericardio sin alteraciones. Linfonodos hiliares y mediastínicos de tamaño normal, con numerosos linfonodos calcificados. Tráquea y bronquios principales permeables. Atelectasia cicatricial parcial del lóbulo medio con gruesas calcificaciones en su espesor. Granulomas calcificados bilaterales. No se observan nódulos pulmonares sospechosos ni condensaciones. Pequeño quiste enfisematoso en el lóbulo superior derecho.
Impresión diagnóstica: Examen sin evidencias de tromboembolismo pulmonar. Signos sospechosas de perforación esofágica a nivel del tercio distal, de estimarse complementar con estudio baritado. Granulomas calcificados bilaterales y atelectasia cicatricial parcial del lóbulo medio. Arterioesclerosis aórtica y coronaria. Dilatación de aorta ascendente.